TC de tórax
Hallazgos: En mediastino anterior se observa una colección espontáneamente hiperdensa, que se extiende desde la altura del arco aortico hacia caudal, donde se demuestra extravasacion de medio de contraste aparentemente desde la zona de los vasos mamarios internos izquierdos. En dicha zona se encontraba el extremo distal del drenaje mediastínico retirado. Ha aparecido un derrame pleural derecho de cuantía importante, también con zonas espontáneamente hiperdensas. El pulmón derecho se observa completamente condensado, con respeto solo de parte del segmento anterior del lobulo superior derecho y segmento medial del lobulo medio. Árbol tráqueo-bronquial principal permeable, salvo un colapso parcial del bronquio intermedio, secundario al derrame pleural. En el pulmon izquierdo se observa discreta disminución de las opacidades pulmonares difusas preexistentes. Derrame pleural izquierdo de moderada cuantía, sin cambios.
Impresión diagnóstica: Hematoma mediastínico anterior, con signos de sangrado activo, posiblemente desde vasos mamarios internos a izquierdos. Hemotórax derecho. Condensación prácticamente global del pulmón derecho, posiblemente secundario al derrame pleural.